TC de tórax

Descripción de hallazgos:
Árbol tráqueo-bronquial principal permeable. Grandes vasos mediastínicos de trayecto y calibre normal, salvo discreta elongación del tronco arterial braquiocefálico derecho. Placas calcificadas en las paredes aorticas. En mediastino se observa algunos linfonodos aumentados de tamaño en la región aorto pulmonar y paratraqueal derecha, los cuales alcanzan hasta 14 mm de diámetro en el eje menor. Densidades irregulares de aspecto cicatricial en ambos lóbulos superiores, asociadas a bronquiectasias por tracción y nódulos calcificados. Nodulo calcificado de 5 mm en el lobulo medio. Nódulo no calcificado de 6 mm de diámetro en el segmento basal lateral del lobulo inferior derecho. Densidades reticulares intralobulillares de distribución cortical en ambos pulmones, con algunas bronquioloectasias por tracción. No se observa panalización. Escasos septos interlobulillares engrosados en las bases. No se observa derrame pleural. Corazón aumentado de tamaño. Derrame pericardico laminar. Calcificaciones en arterias coronarias.

Impresión diagnóstica:
Se corrobora la existencia de enfermedad pulmonar de distribución cortical y con escasos elementos de fibrosis . Lesiones cicatriciales posiblemente secuelas de TBC en ambos lóbulos superiores. Pequeño nodulo de naturaleza indeterminada en el lobulo inferior derecho. Cardiomegalia. Derrame pericardico. Ateromatosis calcica aortica y coronaria.